HALLAZGOS: Árbol traqueo-bronquial principal permeable. Pulmones sin imágenes de condensación ni nódulos mayores de 5 mm. Superficies pleurales y pericardio sin alteraciones. Corazón de tamaño normal. Grandes vasos mediastínicos de trayecto y calibre normales. Como variante anatómica la arteria carótida común izquierda nace del tronco arterial braquiocefálico derecho. No se observa linfonodos mediastínicos aumentados de tamaño. Linfonodo hiliar derecho de 9 mm, inespecífico. Esqueleto torácico sin lesiones destructivas ni infiltrativas evidentes. Pequeño nódulo tiroideo hipodenso de 7 mm.
IMPRESIÓN: Examen sin evidencias de diseminación torácica. Pequeño nódulo tiroideo izquierdo.